TC DE TÓRAX

DESCRIPCIÓN DE HALLAZGOS:
Tráquea y vía aérea central permeable. Compromiso pulmonar difuso caracterizado por opacidad reticular de distribución periférica con compromiso tanto de lóbulos superiores como inferiores, se acompaña de bronquiolectasias por tracción. Mínimo enfisema paraseptal en lóbulos superiores y escasas bulas aisladas. Tractos fibrosos retráctiles en el vértice pulmonar derecho. Ganglios mediastínicos inferiores a 10 mm en ubicación paratraqueal. Arteria pulmonar de calibre normal. Aorta torácica de calibre normal con calcificación del arco. Corazón de tamaño normal. Leve engrosamiento difuso del pericardio, sin calcificaciones (alcanza 2.5 mm). No hay derrame pericárdico ni derrame pleural. Las imágenes del abdomen superior muestran quistes renales izquierdos.

IMPRESIÓN:
Enfermedad pulmonar insterticial con escasos elementos de fibrosis, asociado a leve enfisema pulmonar. Leve engrosamiento del pericardio, difuso. Quiste renal izquierdo. Ateromatosis aórtica y de las arterias coronarias.